Hallazgos: Árbol tráqueo-bronquial principal permeable. No se observan focos de condensación ni nódulos pulmonares de aspecto sospechoso, mayores a 4 mm. Superficies pleurales y pericardio sin alteraciones. Corazón de tamaño normal. Disminución de tamaño de la lesión mediastínica descrita previamente, mide 8 mm Grandes vasos mediastínicos de trayecto y calibre conservado. No se observan adenopatías mediastínicas. No se identifican lesiones óseas traumáticas ni destructivas.
Impresión: Examen sin evidencias de diseminación torácica de primario conocido. Disminución de tamaño de la lesión mediastínica.